Tomografía computada de tórax

Hallazgos:
Árbol tráqueo-bronquial principal permeable. Grandes vasos mediastínicos de trayecto y calibre normal. Pequeños nodulos pulmonares bilaterales, sin cambios con respecto a examen previo. El nodulo en vidrio esmerilado del segmento superior del lobulo inferior derecho ha desaparecido. No se observa derrame pleural. No se observa linfonodos mediastínicos aumentados de tamaño. Corazón de tamaño normal.

Impresión:
Pequeño nódulos pulmonares estables en tamaño.